Hallazgos: Árbol traqueo-bronquial principal permeable. Escasas secreciones mucosas en tráquea distal y bronquios fuentes. Actualmente no se identifica la imagen nodular en la pared posterior del bronquio derecho, posiblemente correspondía a secreciones. Tapones mucosos en bronquios subsegmentarios de lóbulos superiores. Múltiples opacidades nodulares centrolobulillares de densidad en vidrio esmerilado que predominan en lóbulos superiores. Retículo y vidrio esmerilado subplerual, en el aspecto posterior de lóbulos inferiores, de mayor magnitud a derecha, donde se asocia a imágenes quísticas en su espesor. Leve enfisema paraseptal y trazas de centrolobulillar. Bula apical izquierda de 33 mm. Engrosamientos pleuroparenquimatosos en ambos ápices. No se observa nódulos sólidos sospechosos. Superficies pleurales y pericardio sin alteraciones. Dilatación del VI con adelgalzamiento del miocardio y reemplazo graso en pared anterior septal y apical. Leve dilatación aneurismática del ápex. Stent coronarios. Grandes vasos mediastínicos de trayecto y calibre normales. Como variante anatómica origen de la arteria vertebral izquierda del arco aórtico. Ateromatosis irregulares parcialmente calcificadas aorticas, con extensión hacia los vasos supraaorticos. No se observan linfonodos mediastínicos aumentados de tamaño. Esqueleto torácico sin lesiones evidencia de lesiones traumaticas ni destructivas.
Impresión: Sin evidencia de diseminación torácica del primario conocido. Bronquiolitis respiratoria y signos de neumonía intersticial descamativa asociadas al hábito tabáquico. Leve enfisema pulmonar. Cardiopatía coronaria con secuela de infarto al miocardio, con aumento de tamaño VI y dilatación aneurismática del ápex secundarias. Ateromatosis aórtica y de vasos supraórticos.